Descripción de hallazgos: Árbol traqueo-bronquial principal permeable. Pulmones adecuadamente insuflados, sin imágenes de condensación. Nódulos pulmonares calcificados de hasta 3 mm en segmento superior del LID y apicoposterior de LSI, compatibles con granulomas. Superficies pleurales sin alteraciones. Corazón de tamaño normal. Pericardio sin alteraciones. Grandes vasos mediastínicos de trayecto y calibre normales. Como variante anatómica se observa arteria carótida común izquierda emergiendo de tronco arterial braquiocefálico. No se observan linfonodos mediastínicos aumentados de tamaño. Esqueleto torácico sin lesiones.
Impresión diagnóstica: Examen sin signos de diseminación macroscópica torácica de su patología de base.